TC de tórax

Hallazgos:
Catéter venoso yugular izquierdo con extremo distal en vena cava superior Árbol traqueo-bronquial principal permeable. Tubo orotraqueal con extremo distal cercano a la carina. Vidrio esmerilado difuso posiblemente por hipoventilación. Condensaciones bibasales con aspecto de atelectasias pasivas bilaterales. No se observan nódulos mayores de 3 mm. Extenso derrame pleural bilateral levemente mayor a derecha. Superficies pleurales sin alteraciones. Corazón de tamaño normal. Grandes vasos mediastínicos de trayecto y calibre normales. No se observan linfonodos mediastínicos aumentados de tamaño. Esqueleto torácico sin lesiones.

Impresión diagnóstica:
Moderado derrame pleural bilateral asociado a atelectasias pasivas. Tubo orotraqueal cercano a la carina. Leve derrame pericardico.